Descripción de hallazgos: Examen con artefacto de movimiento. Árbol tráqueo bronquial principal impresiona permeable. Foco de condensación en cuña del segmento basal lateral del LII, rodeado de vidrio esmerilado. Ha aumentado la opacidad alargada lobulada del segmento basal posterior del LID. Foco de relleno alveolar con halo en vidrio esmerilado basal posterior en el lóbulo inferior derecho de mayor tamaño que en examen anterior. Ha aparecido un foco de condensación y atelectasia en el segmento lateral del lóbulo medio. Ha aumentado el neumotórax derecho, con tubo de drenaje pleural derecho con extremo distal en región apical lateral del espacio pleural, sin cambios. Material de sutura en superficie del segmento medial del lóbulo medio, con opacidad pulmonar alargada, posiblemente postquirúrgica, sin cambios. No se observa derrame pleural. Persisten signos de trombosis de la arteria interlobar, del lóbulo medio, segmentos basales del LID y de segmento basal lateral del LII, sin cambios respecto a estudios previos. Tronco de la arteria pulmonar, con diámetro de 26 mm sin cambios Cámaras cardíacas de tamaño conservado, con relación VD / VI menor a 1. Neumopericardio leve. Resto de grandes vasos mediastínicos de trayecto y calibre normales. No se observa linfonodos mediastínicos aumentados de tamaño ni lesiones óseas de aspecto agresivo. Prótesis humeral derecha. Aumento de volumen y densidad de las partes blandas de la región perihumeral y supraclavicular derecha, sin cambios. Sonda de alimentación con extremo distal avanzado hacia el abdomen. Mínimo enfisema de partes blandas torácico derecho.
Impresión: Signos de tromboembolismo pulmonar reciente bilateral, sin cambios respecto a examen previo. Focos de condensación en lóbulos inferiores, que pueden corresponder a infartos pulmonares. El foco basal derecho plantea el diagnóstico diferencial de embolía tumoral, mientras el foco del lóbulo medio puede corresponder mayoritariamente a componente atelectásico. Aumento del neumotórax derecho y persistencia del neumomediastino. Aumento de volumen y densidad de las partes blandas perihumerales derechas, sin cambios.